TC de tórax

Hallazgos:
Tráquea y bronquios principales permeables. Corazón de tamaño normal. No se identifica derrame pericárdico. Aorta y tronco supra aórticos principales permeables y de calibre normal. Linfonodos mediastínicos sin alteraciones. No observo focos de condensación ni nódulos. No observo derrame pleural ni neumotórax. Examen en ventana ósea no evidencia hallazgos relevantes que consignar.

Impresión:
Examen sin hallazgos de significado patológico.